Informe de TC de tórax

Descripción de hallazgos:
Obs de leve. Hallazgos. Densidades reticulares y en vidrio esmerilado de distribución predominantemente periférica y basal. Hacia las bases presentan además distribución peribroncovascular y áreas de respeto subpleural . No se observa panal. Escasas imágenes de bronquiolectasias por tracción Tráquea y bronquio principal permeable. Aorta de trayecto y calibre normal. Tronco de la arteria pulmonar dilatado (37 mm). Linfonodo mediastínico discretamente aumentados de tamaño. . Corazón de tamaño normal. Ateromatosis aórtica y coronaria. No se observa derrame pericárdico. No se observa dilatación de esófago. Hallazgos. Enfermedad intersticial difusa con patrón sugerente de NSIP. Dilatación del tronco de la arteria pulmonar